Tomografía computada de tórax
Hallazgos: Examen limitado por presencia de movimientos respiratorios. Se logra buena opacificación de la arteria pulmonar y sus ramas. Se identifican defectos de llene periféricos, algunos lineales intraluminales, en la arteria interlobar , lóbulo medio, lóbulo inferior derecho y língula, asociado a disminución de calibre hacia distal de las arterias de los territorios afectados. Tronco de la arteria pulmonar de 22 mm de diámetro, aunque presenta artefacto de movimiento. Cámaras cardiacas de tamaño conservado, con relación VD/VI < 1. Grandes vasos mediastínicos sin alteraciones. Arteria bronquial derecha dilatada, mide 2.8mm e izquierda, de calibre normal. Adenopatías mediastínicas de hasta 12mm en grupo paratraqueal inferior izquierdo. Superficies pleurales y pericardio sin alteraciones. Árbol traqueo-bronquial principal permeable. Pulmones evaluables parcialmente, se encuentran hipoinsuflados y con artefactos de movimiento. Opacidades mal definidas, en vidrio esmerilado bilaterales. Condensación basal izquierda y en el lóbulo medio. Algunos nódulos poligonales subpleurales de menos de 4mm, que impresionan como linfonodos. Sonda enteral avanzada hasta la unión entre la primera y la segunda porción del duodeno. Esqueleto torácico sin lesiones traumáticas ni infiltrativas evidentes.
Impresión: Examen sin evidencias de tromboembolismo pulmonar agudo. Signos de TEP crónico bilateral, sin sobrecarga derecha. Condensación basal izquierda y del lóbulo medio. Ssugiere controlar post tratamientoe